Tomografía computada de tórax
Antecedentes clínicos: Masa abdominal.
Hallazgos: Vía aérea central principal permeable. No se identifican focos de condensación. Nódulo pulmonar sólido adyacente a la cisura en lóbulo medio de 6 mm y otro de 3 mm en el segmento apicoposterior del lóbulo superior izquierdo. Atelectasias bilaterales siendo las más significativas las atelectasias parciales del segmento medial del lóbulo medio y de la língula. Quistes enfisematosas y trazas de enfisema centroacinar. Corazón de tamaño normal. Calcificaciones coronarias y en planos valvulares aórtico y mitral. Grandes vasos mediastínicos de calibre normal. Calcificaciones parietales en aorta y tronco arterioso braquiocefálico derecho. Pericardio fino, sin derrame. Superficies pleurales sin alteraciones. Linfonodos mediastínicos y axilares menores de 10 mm. Pequeñas adenopatías en cadenas mamarias internas bilaterales de 3 y 5 mm a derecha e izquierda respectivamente. Adenopatía retrocrural derecha de hasta 16 mm. Esqueleto torácico sin lesiones agresivas evidentes.
Impresión: Pequeños nódulos pulmonares, indeterminados. Leve enfisema pulmonar. Ateromatosis aórtica y coronaria. Calcificaciones en planos valvulares aórtico y mitral. Adenopatías retrocrural y en cadena mamaria interna.